Descripción de hallazgos:
Aorta torácica permeable, presenta una imagen distal con morfología en semiluna espontáneamente hiperdensa que se extiende desde la raíz aórtica hasta su porción ascendente, sin compromiso de los vasos supraaórticos ni del origen de las arterias coronarias. Trayecto tortuoso y dilatación aneurismática de toda la aorta descendente torácica de hasta 45 mm de diámetro, a nivel dorsal medio cruza la línea media hacia la derecha, con leve acodamiento. Presenta placas de ateromas parietales predominantemente calcificadas. No se identifica flaps de disección ni cambios inflamatorios perivasculares. Troncos supra-aórticos permeables, de trayecto conservado, tortuosos y algo dilatados. Medidas de la aorta: Anillo valvular aórtico: 23 x 21 mm. Porción sinusal: 30 x 30 x 35 mm. Unión sino-tubular: 27 x 28 mm. Aorta ascendente proximal: 34 mm. Aorta ascendente distal: 36 x 38 mm. Arco aórtico transverso: 33 mm. Arco aórtico distal: 32,5 mm. Istmo: 48 x 46mm. Aorta descendente proximal: 45 mm Aorta descendente distal: 37 mm Tronco de la arteria pulmonar de calibre normal, mide 25 mm de diámetro. Corazón de tamaño normal, con aumento del grosor de las paredes del VI. Calcificaciones en arterias coronarias. No se observa adenopatías mediastínicas. Superficies pleurales y pericardica sin alteraciones. Leve cantidad de líquido pericárdico. Árbol traqueo-bronquial principal permeable, la carina y el segmento proximal de los bronquios fuentes están comprimidos por la aorta descendente. No se observa imágenes de condensación ni nódulos pulmonares de carácter sospechoso. Nódulo de 5 mm en la língula (imagen 174), inespecífico. Pequeño quiste aéreo en el segmento basal posterior del lóbulo inferior izquierdo, inespecífico. Esqueleto torácico sin lesiones traumáticas ni infiltrativas evidentes. Lesiones escleróticas de los cuerpos vertebrales dorsales medios y lumbares altos, de aspecto degenerativo.

Impresión diagnóstica:
Compatible con hematoma intramural de aorta ascendente (Standford A). Severa dilatación de la aorta descendente, con compresión de la vía aérea. Ateromatosis aorto-coronaria. Hipertrofia ventricular izquierda.